Tomografía computada de tórax
Descripción de hallazgos: Árbol tráqueo bronquial principal permeable, persiste un engrosamiento en paredes bronquiales difuso de menor cuantía que en estudio previo. En el parénquima pulmonar no se han agregado focos de condensación, persiste atelectasia pasiva de lóbulos inferiores en el contexto de derrame pleural bilateral el cual ha aumentado respecto al estudio previo, siendo actualmente de cuantía moderada, alcanza un espesor de 3,2 cm a derecha y 1,9 cm a izquierda, no observo realce de las hojas pleurales ni signos de encapsulamiento. En el mediastino no se observa adenopatías, hay una sonda por esófago torácico con extremo distal dirigido al abdomen. Tubo traqueal bien posicionado. Aorta torácica con extensas calcificaciones parietales extendidas hacia los troncos supra aórticos, también presentes en las arterias coronarias, no hay dilatación aórtica. Corazón de tamaño normal, no observo derrame pericárdico.
Impresión: Aumento del derrame pleural bilateral. Persistencia de los fenómenos atelectásicos bi basales.